Hallazgos: Examen técnicamente adecuado, con buena opacificación de la arteria pulmonar y sus ramas. No se observan defectos de llene en el árbol arterial pulmonar compatibles con trombos. Tronco de la arteria pulmonar de 25 mm de diámetro. Cámaras cardiacas de tamaño conservado, con relación VD/VI < 1. Grandes vasos mediastínicos de trayecto y calibre conservados. Tortuosidad de la aorta descendente. Gruesas calcificaciones a nivel del anillo aórtico. Ateromatosis cálcica aorto-coronaria, de mayor cuantía en arco aórtico. No se observa linfonodos mediastínicos aumentados de tamaño. Linfonodos interlobares y lobares derechos calcificados. Superficies pleurales sin alteraciones, sin derrame. Pericardio fino. Árbol traqueo-bronquial principal permeable. Opacidades reticulares de distribución periféricas, que se hacen más confluentes hacia las zonas dependientes, que podría estar en contexto de hipoinsuflación. No se observa imágenes de condensación, ni nódulos de aspecto sospechosos. Cuerpo óseo corticado, en situación anterior a la escapula izquierda, que podría corresponder a variante de centro de osificación de no-unión de la coracoides distal. No se observa lesiones óseas traumáticas ni infiltrativas. Hernia hiatal por deslizamiento.
Impresión: Examen sin evidencias de tromboembolismo pulmonar. Ateromatosis cálcica aorto-coronaria. Hernia hiatal por deslizamiento.